TC de tórax
Hallazgos: Cambios posquirúrgicos de mastectomía parcial izquierda con marcador metálico en el espesor mamario. No se identifican masas ni nódulos en el tejido mamario por este método. Tampoco se aprecian adenopatías axilares. Árbol traqueobronquial principal permeable. Parénquima pulmonar sin imágenes de condensación. Retículo periférico que se normaliza en prono, hipoventilatorio. Nódulo pulmonar de 5 mm, en el segmento apicoposterior del LSI (imagen 111) parcialmente calcificado sin cambios, posiblemente granuloma. Otros nódulos pulmonares bilaterales menores a 4 mm, de similiar tamaño que en estudio previo (imágenes 71, 98, 158 y 209). Superficies pleurales y pericardio sin alteraciones. Corazón de tamaño normal. Grandes vasos mediastínicos de trayecto y calibre normales. Como variante anatómica se aprecia origen de la vertebral izquierda desde el arco aórtico. No se observa linfonodos mediastínicos aumentados de tamaño. Aumento de tamaño de linfonodo cervical posterior derecho, mide 11 mm (antes 8mm) en imagen 30. No se aprecia lesiones óseas traumáticas ni destructivas.
Impresión diagnóstica: Aumento de tamaño de la adenopatía cervical posterior derecha. Nódulos pulmonares estables en tamaño. Cambios posquirúrgicos de mastectomía parcial izquierda.